Hallazgos:
Árbol tráqueo-bronquial principal permeable. No se observan nódulos descritos en examen previo ni nuevos nódulos. Densidad reticular intralobulillar predominantemente periférica y en lóbulos inferiores asociada a bronquiolectasias por tracción, lo que es mas evidente que en estudio previo. No se observa panalización. Linfonodos mediastínicos menores a 10 mm. No se visualizan adenopatías descritas en examen anterior. Grandes vasos mediastínicos de trayecto y calibre normal. Calcificaciones parietales aorticas. No se observa derrame pleural. Corazón de tamaño normal.

Impresión diagnóstica:
Regresión completa de nódulos pulmonares y adenopatías mediastínicas, evolución sugerente de sarcoidosis. Signos de enfermedad pulmonar difusa con elementos de fibrosis, y leve progresión.